Tomografía computada de tórax

Hallazgos:
Árbol tráqueo-bronquial principal permeable. Grandes vasos mediastínicos de trayecto y calibre normal. Pulmones bien insuflados, sin sombras de condensación . Los nódulos pulmonares descritos en tomografía previa no han aumentado de tamaño. Se realizaron cortes finos y ambos arrojan densidad en rango calcico, observándose además que el nódulo previamente descrito en el segmento lingular en realidad se ubica en el anteromedial del lobulo inferior. Persisten las zonas pulmonares de menor atenuación con vasos de menor calibre y la discreta dilatación cilíndrica y aumento de grosor de las paredes de bronquios subsegmentarios, esto ultimo particularmente en los lóbulos inferiores. No se observa derrame pleural. No se observa linfonodos mediastínicos aumentados de tamaño. Corazón de tamaño normal.

Impresión:
Imágenes compatibles con enfermedad de la vía aérea periférica posiblemente como manifestación de su enfermedad de base. Nódulos pulmonares en los segmentos mencionados, actualmente calcificados, de aspecto benigno.